DESCRIPCIÓN DE HALLAZGOS: Discreta disminución de calibre de la tráquea proximal Grandes vasos mediastínicos de trayecto y calibre normal. Linea venosa en vena cava superior. Disminución de volumen de ambos lóbulos inferiores. Extenso foco de condensación del lóbulo inferior izquierdo. Aumento de grosor de las paredes bronquiales del LID y foco de condenación peribroncovascular en el segmento basal lateral. Densidades centrolobulillares en ambos lóbulos inferiores y segmento posterior del LSD. No se observa derrame pleural. No se observa linfonodos mediastínicos aumentados de tamaño. Corazón de tamaño normal. Ascenso de la cupula frenica izquierda. Litiasis puntiforme en el grupo caliciario superior del riñon izquierdo.
IMPRESIÓN: Imagenes compatibles con focos neumónicos y de bronquiolitis infecciosa.